INFORME DE TC DE TÓRAX

HALLAZGOS:
Examen técnicamente adecuado, con buena opacificación de la arteria pulmonar y sus ramas. No se observa defectos de llene en el árbol arterial pulmonar. Tronco de la arteria pulmonar de 25 mm de diámetro. Cámaras cardiacas de tamaño conservado, con relación VD/VI < 1. Restantes vasos mediastínicos sin alteraciones. No se observa linfonodos mediastínicos aumentados de tamaño. Superficies pleurales y pericardio sin alteraciones. Derrame laminar pleural derecho. Árbol traqueo-bronquial principal permeable. No se observa focos de condensación ni nódulos mayores a 5 mm. Finas bandas atelectásicas bibasales. Esqueleto torácico sin lesiones infiltrativas evidentes. Catéter central yugular derecho con extremo distal en aurícula derecha. Esplenomegalia.

IMPRESIÓN DIAGNÓSTICA:
Examen sin evidencias de tromboembolismo pulmonar.